Tomografía computada de tórax

Hallazgos:
Árbol tráqueo-bronquial principal de calibre conservado. Linfonodos subcarinales y paratraqueales inferiores de hasta 13 mm en el eje menor, con calcificaciones puntiformes difusas, adenopatías hiliares bilaterales tabbien calcificadas que determinan estenosis bronquial perihiliar bilateral, especialmente en bronquios del LM y LII, los que muestran atropamiento aereo en espiración. Engrosamiento parietal difuso de la via aerea, bronquiectasias cilindricas en lingula, LM y LSI. Nódulos de distribución peribronquial y predominio en lóbulos superiores y medio. Escaso enfisema centrolobulillar en lóbulos superiores. Atelectasias subsegmentarias en bases. Cicatrices parenquimatosas lineales en LSD y LSI. No se observa derrame pleural. Grandes vasos mediastínicos de trayecto normal. Aumento del diámetro del tronco de la arteria pulmonar que mide 37 mm de diámetro. Calcificaciones parietales aórticas y de las arterias coronarias. Corazón de tamaño normal, no hay engrosamiento ni calcificación del pericardio.

Impresión:
Signos compatibles con mediastinitis e hileitis fibrosantes, asociado a patrón micronodular pulmonar sugiere una neumoconiosis. Alteración difusa de la vía aérea. Aumento del diámetro del tronco de la arteria pulmonar compatible con hipertensión pulmonar. Ateromatosis cálcica de la aorta y de las arterias coronarias.